TC DE TÓRAX

DESCRIPCIÓN DE HALLAZGOS:
Artefacto por movimiento respiratorio. Adecuado contraste de la arteria pulmonar y sus ramas principales. No se observa defectos de llene sugerentes de trombosis de tipo agudo ni crónico. Tronco arterial pulmonar de 28 mm. Corazón aumentado de tamaño, a expensas principalmente de las aurículas. No se observa derrame pericárdico. Calcificaciones en arterias coronarias. Calcificaciones parietales aórticas y en troncos supraaórticos. No se observa adenopatías mediastínicas. No se identifica derrame pleural. Vía aérea principal permeable. Pequeños focos de relleno alveolar peribroncovasculares en lóbulo inferior derecho y en la periferia del segmento lateral del lóbulo medio. Atelectasia parcial del lóbulo superior derecho. Opacidad en banda basal izquierda. No se identifica nódulos sospechosos. Patrón de atenuación en mosaico pulmonar bilateral. Esqueleto sin lesiones infiltrativas. Cambios degenerativos de columna dorsal e incurvación escoliótica de columna dorsal de convexidad derecha. Hernia de la línea media supraumbilical con contenido adiposo y asas de colon transverso.

IMPRESIÓN DIAGNÓSTICA:
Sin evidencias de tromboembolismo pulmonar. Cardiomegalia. Pequeños focos de relleno alveolar pulmonares derechos de aspecto inflamatorio. Ateromatosis aortocoronaria y de troncos supraaórticos. Hernia de la línea media supraumbilical con contenido adiposo y colon transverso.